Tomografía computada de tórax
Hallazgos: Árbol tráqueo bronquial principal permeable. Nódulo de 4 mm en segmento lateral del lóbulo inferior izquierdo, sin variación respecto a estudio previo. No se observa otros nódulos pulmonares. No hay signos de derrame pleural. Aorta y arteria pulmonar de calibre normal. Corazón de tamaño normal, no hay alteraciones en el pericardio. Esófago toráxico de características conservadas. No hay adenopatías mediastínicas.
Impresión: Nódulo subcentimétrico del lóbulo inferior izquierdo, estable respecto a control previo,